TC de tórax
Hallazgos: Examen técnicamente adecuado, con buena opacificación de la arteria pulmonar y sus ramas. No se observan defectos de llene en el árbol arterial pulmonar compatibles con trombos. Tronco de la arteria pulmonar de 22 mm de diámetro. Cámaras cardiacas de tamaño conservado, con relación VD/VI < 1. Grandes vasos mediastínicos de calibre y trayecto conservado . Aorta ascedente mide 20 mm y la aorta descendente mide 15 mm No se observan linfonodos mediastínicos aumentados de tamaño. Superficies pleurales y pericardio sin alteraciones. Árbol traqueo-bronquial principal permeable. No hay imágenes de condensación ni nódulos solidos mayors a 3 mm Pequeña banda atelectasica en segmento basal lateral izquierdo Parenquima tiroídeo sin alteraciones Esqueleto torácico sin lesiones.
Impresión: Examen sin evidencias de tromboembolismo pulmonar